Tomografía computada de tórax

Descripción de hallazgos:
Tráquea y árbol bronquial principal permeable. Opacidades en vidrio esmerilado subpleurales posteriores, que se resuelven con el prono e impresionan por decúbito. No se observan focos de condensación. Discreto engrosamiento liso de los septos y opacidades tenues en vidrio esmerilado, algo mayor hacia lóbulos superiores. Pequeños nódulos pulmonares calcificados, benignos. Dos pequeñas imágenes nodulares sólidas basales izquierdas, ambos menores de 5mm y de morfología poligonal, con aspecto de linfonodos intrapulmonares. En el lóbulo inferior izquierdo, se observan dos pequeños quistes de pared fina de 7 mm, inespecíficos. No se observa derrame pleural ni neumotórax. Corazón de tamaño normal. No se observa derrame pericárdico. Grandes vasos mediastínicos de trayecto y calibre normal. El tronco de la arteria pulmonar mide 25 mm. Linfonodo subcarinal de 10 mm. Hernia hiatal por deslizamiento. Leve espondilosis dorsal. No se observan lesiones óseas de aspecto agresivo.

Impresión:
Hernia hiatal. Discreto engrosamiento liso de los septos, que pudiera ser congestivo.